Informe de TC de tórax
Descripción de hallazgos: Árbol traqueo bronquial principal permeable. Enfisema paraseptal de predominio en regiones apicales, sin cambios respecto a estudio previo. Nódulos pulmonares bilaterales, los cuales demuestran en su mayoría estabilidad respecto a su tamaño. El nódulo ubicado en el segmento superior del lóbulo inferior derecho (imagen 162) ha aumentado su tamaño, en el estudio previo media 4 mm v/s 5.7 x 4.4 mm en el examen actual. No observo focos de condensación. No observo derrame pleural. Corazón de tamaño normal. Pericardio sin alteraciones. Grandes vasos mediastínicos de trayecto y calibre conservado. Ateromatosis aórtica. No se identifican linfonodos mediastínicos aumentados de tamaño. No se observa lesiones óseas traumáticas ni destructivas en el esqueleto óseo torácico.
Impresión diagnóstica: Enfisema pulmonar. Nódulo basal derecho de mayor tamaño que en estudios previos. Resto de los nódulos estables. Ateromatosis aórtica. Se sugiere considerar evaluación histológica.